Informe de TC de tórax
Hallazgos: Examen técnicamente adecuado, con buena opacificación de la arteria pulmonar y sus ramas. No se observa defectos de llene en el árbol arterial pulmonar compatibles con trombos. El tronco de la arteria pulmonar mide 28 mm de diámetro. Cámaras cardiacas de tamaño conservado, con relación VD/VI < 1. Grandes vasos mediastínicos de trayecto y calibre habituales. Leve ateromatosis cálcica aórtica. No se observa linfonodos mediastínicos aumentados de tamaño. Superficies pleurales y pericardio sin alteraciones. Arbol traqueo-bronquial principal permeable. Extensa progresión de los focos de vidrio esmerilado bilaterales, los que se asocian a engrosamiento septal interlobulillar, presentando mayor extensión en todos los lóbulos pulmonares, con áreas de mayor densidad, especialmente en el lóbulo inferior derecho. Nódulo tiroideo derecho y quiste renal izquierdo, sin cambios. Esqueleto torácico sin lesiones de aspecto agresivo.
Impresión: Examen sin evidencia de tromboembolismo pulmonar. Mayor extensión y densidad de los focos de vidrio esmerilado bilaterales, compatibles con progresión de neumonía multifocal por COVID 19. Nódulo tiroideo derecho y quiste renal izquierdo conocidos, sin cambios.